Hallazgos:
Árbol traqueo-bronquial principal permeable. Impactaciones mucosas subsegmentarias apicales. Banda parenquimatosa con gruesas calcificaciones en el segmento basal anterior del LID, de aspecto fibrocicatricial. Opacidades nodulares en vidrio esmerilado apical derecha de 4 mm (imagen 42) y otro de 3 mm en el segmento superior del LID (imagen 100). Engrosamientos pleuroparenquimatosos biapicales. No se observan imágenes de condensación. No se identifica derrame pleural ni neumotórax. Corazón de tamaño normal, sin derrame pericárdico. Tronco de la arteria pulmonar dilatado, mide 33 mm de diámetro. Leve dilatación de la aorta ascendente, mide 40 mm. Escasas placas calcificadas parietales aórticas y supraaórticas. No se observan adenopatías mediastínicas ni axilares. Esqueleto torácico sin lesiones de aspecto agresivo. Diminución de la densidad hepática.

Impresión:
Bandas fibrocicatricial parcialmente calcificada en el lóbulo inferior derecho. Pequeñas opacidades nodulares en vidrio esmerilado derechas, de aspecto inflamatorio-infeccioso. Leve dilatación del tronco arteria pulmonar y la aorta ascendente. Ateromatosis aórtica y de vasos supraórticos. Esteatosis hepática.